Informe de TC de tórax

Hallazgos:
Árbol traqueo bronquial permeable, de calibre conservado. Arterias pulmonares inter lobares aumentadas de calibre, resto de vasos mediastínicos de calibre y configuración habitual. Vasos supra aórticos de aspecto conservado. Se identifican múltiples adenopatías mediastínicas de hasta 12 mms. Aproximadamente, a nivel paratraqueal, ventana aorto-pulmonar y conglomerado sub-carinal. Corazón aumentado de tamaño, calcificación de plano valvular aórtico. Campos pulmonares bien expandidos. Se identifican múltiples focos de relleno alveolar, el mayor de los cuales se observa en los segmentos lateral y antero medial izquierdo del lóbulo inferior izquierdo, se observa expandido, con desplazamiento de la cisura y área más hipodensa central, también visible en los otros focos de condensación presentes, algunos de los cuales tienen aspecto nodular. Hacia las bases se observan opacidades centrolobulillares y septos engrosados compatibles con edema. Leve cantidad de derrame pleural a derecha. No observo signos de neumotórax. Ascitis en cortes visibles de abdomen.

Impresión diagnóstica:
Focos múltiples de condensación asociados a áreas de necrosis, de aspecto neumónico, considerar émbolos sépticos dado el aspecto nodular de algunos de estos. Adenopatías mediastínicas de aspecto reactivo. Leve cantidad de derrame pleural bilateral. Posible estenosis valvular aórtica y signos de hipertensión pulmonar.